Informe de TC de tórax

Hallazgos:
Árbol tráqueo-bronquial principal permeable. Grandes vasos mediastínicos de calibre normal. Placas de ateroma calcificadas parietales aórticas. Pulmones sin imágenes de condensación. Algunas densidades nodulares centrolobulillares menores de 3 mm periféricas en lóbulos superiores, inespecíficas. Nódulo de 4 mm en segmento anterior del lóbulo superior derecho. Banda parenquimatosa con calcificaciones gruesas en la región medial del lóbulo superior izquierdo, de aspecto residual. No se observa derrame pleural. No se observan linfonodos mediastínicos aumentados de tamaño. Corazón de tamaño normal.

Impresión diagnóstica:
Pequeño nódulo pulmonar derecho de naturaleza indeterminada. Ateromatosis aórtica.